Hallazgos:
Árbol tráqueo-bronquial principal permeable, identificándose dos traqueoceles hacia el aspecto póstero-lateral derecho de la tráquea, el mayor de 8 mm. No se observa imágenes de condensación. No se identifica nódulos sospechosos. Superficies pleurales y pericardio sin alteraciones. Corazón de tamaño conservado. Grandes vasos mediastínicos de trayecto y calibre conservado. No se identifica linfonodos mediastínicos mayores a 10 mm. Esqueleto óseo torácico sin evidencia de lesiones óseas traumáticas o destructivas. Lesión focal hepática hipodensa de 17 mm en el lóbulo derecho, posiblemente quiste.

Impresión:
Sin hallazgos significativos.